Hallazgos:
Vía aérea principal permeable. No se observan imágenes de condensación ni nódulos pulmonares mayores de 4 mm. Superficies pleurales sin alteraciones. Corazón de tamaño normal. Pericardio sin alteraciones. Grandes vasos mediastínicos e hiliares de trayecto y calibre conservado. No se observan linfonodos mediastínicos aumentados de tamaño. Hemangioma en cuerpo vertebral de T10. Leve espondilosis dorsal. Esqueleto torácico sin evidencias de lesiones infiltrativas.

Impresión diagnóstica:
Examen sin evidencias de diseminación torácica.